Descripción de hallazgos:
Examen técnicamente adecuado, con buena opacificación de la arteria pulmonar y sus ramas. No se observan defectos de llene en el árbol arterial pulmonar compatibles con trombos. Tronco de la arteria pulmonar de 21 mm de diámetro. Ventrículo derecho severamente comprimido a expensas de una colección mediastínica de 110 x 90 mm, homogénea, con un nivel líquido-líquido, que puede corresponder a un hematoma. En el mediastino se observa pequeños focos con densidad de aire, que puede corresponder a neumomediastino, esperable en contexto post quirúrgico. Grandes vasos mediastínicos sin alteraciones. Adenopatías perihiliares derechas de hasta 13 mm. Derrame pleural leve a izquierda. Árbol traqueo-bronquial principal permeable. Pulmones adecuadamente insuflados, sin imágenes de condensación ni nódulos. Opacidades reticulares basales izquierdas, posiblemnete hipoventilatorias. Bandas atelectásicas basales izquierdas. Esqueleto torácico sin lesiones destructivas. Suturas metálicas esternales, continuas. Prótesis valvular aórtica. Vía venosa central con extremo distal en ventrículo derecho.

Impresión:
Examen sin evidencias de tromboembolismo pulmonar. Colección mediastínica derecha, puede corresponder a un hematoma, la cual determina severo efecto de masa sobre el ventrículo derecho. Adenopatías perihiliares derechas. Derrame pleural leve a izquierda. NOTA: Examen visto en estación con mèdico de sala.